Descripción de hallazgos: Traquea y bronquios principales permeables. Se visualiza de forma parcial ocupación de la hipofaringe en su aspecto anterolateral izquierdo por tejido con densidad de partes blandas en la base de la lengua-epiglotis con disminución de calibre de la columna aérea e imagen sugerente de cuerpo extraño ovalado con densidad cálcica de 9 x 3 x 3 mm. Pulmones poco insuflados. No identifico focos de condensación ni nódulos sospechosos. Nódulo sólido poligonal pericisural de 4 mm con aspecto de linfonodo. Algunas opacidades en vidrio esmerilado en áreas declives de aspecto hipoventilatorio. No se aprecia derrame pleural ni neumotórax. Corazón impresiona aumentado de tamaño a expensas del ventrículo izquierdo, el que presenta pared algo adelgazada en este estudio no gatillado y aneurisma/divertículo en el apex de 11 mm de fondo y cuello de 8 mm. No se observa derrame pericárdico significativo. Grandes vasos mediastínicos permeables, de trayecto y calibre normales. No se observan adenopatías mediastínicas ni axilares. Esófago de calibre normal, sin evidencias de cuerpo extraño en su interior. No se aprecian cambios inflamatorios del mediastino, colecciones ni neumomediastino. Esqueleto torácico sin evidencia de lesiones óseas de aspecto agresivo. Tiroides aumentada de tamaño de forma difusa con realce heterogéneo. De forma incidental se aprecia esteatosis hepática.
Impresión: Imagen sugerente de cuerpo extraño en la hipofaringe asociado aumento de volumen de la blandas de la epiglotis-base de la lengua adyacentes y disminución de calibre de la vía aérea este nivel. Se sugiere evaluación dirigida. Cardiomegalia y aneurisma/divertículo apical del ventrículo izquierdo, se sugiere estudio dirigido. Bocio. Esteatosis hepática.